Tomografía computada de tórax
Descripción de hallazgos: Árbol traqueo-bronquial principal permeable, con leve engrosamiento de las paredes bronquiales. Pulmones sin imágenes de condensación. Se han resuelto completamente las opacidades pulmonares en vidrio esmerilado que se observaban en el estudio previo. En este control se observan dos opacidades nodulares en el segmento posterior del lóbulo superior derecho, de similar tamaño que en el estudio previo, miden 5 y 3 mm. No se observa derrame pleural. Corazón de tamaño normal. Grandes vasos mediastínicos de calibre y trayecto normales. No se observa linfonodos mediastínicos ni hiliares pulmonares aumentados de tamaño. Esqueleto torácico sin lesiones destructivas ni infiltrativas evidentes.
Impresión: Regresión de la opacidades parenquimatosas en vidrio esmerilado descritas en estudio previo. Nódulos pulmonares inespecíficos y sin cambios significativos.